HALLAZGOS:
Vía aérea principal permeable. No se observa imágenes de condensación. Finas opacidades reticulares bilaterales periféricas, con leve predominio en bases pulmonares, asociadas a algunas bronquiectasias por tracción y bandas parenquimatosas subpleurales, hallazgos que no muestran cambios significativos al comparar con examen previo disponible y que impresiona comprometer menos del 20% del parénquima pulmonar. No se identifica panalización. Nódulo calcificado de 5 mm en el segmento ápico-posterior del LSI, benigno. No se observa nódulos pulmonares sospechosos. Fina banda parenquimatosa cicatricial en el lóbulo superior derecho. No se observa engrosamiento pleural ni derrame. Persiste leve derrame pericárdico. Corazón de tamaño normal. Grandes vasos mediastínicos de calibre normal. Ateromatosis en arterias coronarias. No se identifica adenopatías hiliares ni mediastínicas. Esófago de calibre conservado. Espondilosis multisegmentaria. No se observa lesiones óseas destructivas.

IMPRESIÓN:
Signos de enfermedad pulmonar intersticial leve, en contexto de enfermedad de base, estable. Leve derrame pericárdico. Ateromatosis coronaria.